Tomografía computada de tórax

Hallazgos:
Vía aérea principal permeable. Ha aumentado el compromiso intersticial al comparar con estudio previo. Actualmente se observa mayor vidrio esmerilado y un patrón reticular de predominio periférico con algunas bronquiectasias por tracción. No se observa panalización. Este compromiso presenta gradiente ápico basal. No se observa aparición de nódulos pulmonares sospechosos ni focos de condensación. Superficies pleurales y pericardio sin alteraciones. Corazón de tamaño normal. Grandes vasos mediastínicos de trayecto y calibre normales. Ateromatosis calcificada aorto-coronaria. No se observa linfonodos mediastínicos aumentados de tamaño. Pequeño foco de enostosis glenoideo izquierdo. Esqueleto torácico sin lesiones infiltrativas. Reservorio de quimioterapia en región pectoral derecha con extremo distal del catéter en vena cava superior. Llama la atención la disminución de calibre del tronco venoso braquiocefálico derecho, lo que sugiere secuelas de trombosis. Hernia de Bochdalek derecha con contenido adiposo.

Impresión:
Examen sin evidencia de diseminación intratorácica de primario conocido. Enfermedad pulmonar intersticial difusa con algunos elementos de fibrosis, posiblemente secundario a quimioterapia. Ateromatosis cálcica aorto-coronaria.